Informe de TC de tórax
Hallazgos: Examen técnicamente adecuado, con buena opacificación del tronco arterial pulmonar y sus ramas. No se observa defectos de lleno sugerentes de trombos. El tronco de la arteria pulmonar de calibre normal, mide 22,5 mm. Resto de los grandes vasos mediastínicos de trayecto calibre normales. Tenues placas de ateroma cálcicas en arco aórtico. Corazón de de tamaño normal, con relación VD/VI <1. No se observa derrame pericárdico. Superficies pleurales sin alteraciones. No se observan adenopatías mediastínicas, hiliares ni axilares. Vía aérea central permeable. Atelectasias subsegmentarias bibasales y en menor grado en língula y lóbulo medio. No se observan focos de condensación ni nódulos sospechosos. Tampoco hay evidencia de lesiones óseas traumáticas ni destructivas.
Impresión: Examen negativo para tromboembolismo pulmonar. Leve ateromatosis aórtica.